TC de tórax
Descripción de hallazgos: Árbol tráqueo bronquial principal permeable, con algunas secreciones traqueales. No se observan focos de condensación. Opacidades en vidrio esmerilado bilateral mayor a derecha, asociado a leve engrosamiento bronquial y algunas opacidades reticulares. Atelectasias subsegmentarias bibasales. Opacidad nodular de forma irregular en el segmento apico posterior del lóbulo superior izquierdo que mide 12 mm en su diámetro mayor con algunas lesiones nodulares pequeñas satélite. Superficie pleural y pericardio sin alteraciones. Corazón de tamaño conservado. Placas de ateromas calcificadas coronarias. Vasos mediastínicos de calibre y trayecto conservado. Cambios post quirúrgicos en región cervical parasagital izquierda, con aumento de atenuación del tejido adiposo, asociado a mínima cantidad de líquido y algunas burbujas aéreas. Engrosamiento parietal difuso del esófago cervical y del esófago torácico en su tercio proximal. Adenopatía paratraqueal inferior derecha de 12 mm. Cambios degenerativos de columna dorsal. Fracturas antiguas del arco posterior de la cuarta costilla derecha y arco posterior de 5ª costilla izquierda. No observo lesiones óseas de aspecto agresivas esqueleto torácico.
Impresión diagnóstica: Opacidades en vidrio esmerilado bibasales mayor a derecha y opacidad nodular del lóbulo superior izquierdo. Puede estar en contexto inflamatorio infeccioso. Cambios inflamatorios cervical inferior y anterior y asociado a engrosamiento parietal en esófago cervical y proximal torácico, que impresionan como cambios post quirúrgicos. Adenopatía mediastínica. Ateromatosis cálcica coronaria. Fracturas costales antiguas.